Informe de TC de tórax

Hallazgos:
Árbol traqueobronquial principal permeable. No se identifican imágenes de condensación ni nódulos pulmonares de aspecto sospechoso. Tenues opacidades hipoventilatorioas en vidrio esmerilado bibasales, que se resuelven en adquisición en prono. Pequeña opacidad nodular poligonal pericisural izquierda de 4 mm, con aspecto de linfonodo intrapulmonar. Grandes vasos mediastínicos de calibre y trayecto conservados. Superficies pleurales y pericardio sin alteraciones. Corazón de tamaño normal. No identifico adenopatías mediastínicas ni axilares. Esqueleto torácico sin lesiones agresivas.

Impresión:
Examen sin hallazgos patológicos significativos.